ANTECEDENTES CLINICOS: Psicosis lúcida v/s encefalitis autoinmune. Descartar neoplasia.

Impresión diagnóstica:
Árbol traqueo-bronquial principal permeable. Bandas pleuro-pulmonares en los ápices pulmonares de aspecto crónico. No se observa imágenes de condensación. Nódulos pulmonares sólidos pericisurales derechos, el mayor de 6 mm en el segmento superior del lóbulo inferior (imagen 157). No se identifica nódulos de aspecto sospechoso. No se observa derrame pleural. Pericardio fino. Silueta cardiaca de tamaño normal. Grandes vasos mediastínicos de trayecto y calibre conservados. No se observa linfonodos mediastínicos aumentados de tamaño. No se observan lesiones óseas traumáticas ni infiltrativas. Glándula tiroides atrófica. IMPRESION TOMOGRAFICA: Pequeños nódulos pulmonares derechos, posiblemente correspondan a linfonodos intrapulmonares.